TC de tórax
Hallazgos: Árbol tráqueo-bronquial principal permeable. Grandes vasos mediastínicos de trayecto y calibre normal. Aorta ascendente mide 30 mm. Aorta descendente mide 25 mm. Tronco de la arteria pulmonar mide 27 mm. Bandas parenquimatosas retractiles en segmento posterior del LID, segmento lingular del LSI y segmento basal lateral del LII, de morfología mas aplanada en comparación a estudio previo. Nódulos en vidrio esmerilado bilaterales menores de 5 mm. El mayor está en el segmento apicoposterior del LSD y mide 7 mm (imagen 84). Nódulos sólidos menores de 5 mm (imágenes 44,128, 131, 154, 157), sin variación. No han aparecido nuevos nódulos. No se observa derrame pleural. No hay linfonodos mediastínicos aumentados de tamaño. Corazón de tamaño normal. Placa cálcica en aorta.
Impresión diagnóstica: Nódulos bilaterales sólidos y sub-solidos, de carácter indeterminado sin cambios significativos. Bandas cicatriciales pulmonares bilaterales, una de ellas corresponde a lesión tipo atelectasia redonda visible en estudio previo. Ateromatosis aórtica.